Informe de TC de tórax

Hallazgos:
Árbol traqueo-bronquial principal permeable. No se observa focos de condensación ni nódulos pulmonares. No se observa derrame pleural. Corazón de tamaño normal. Pericardio sin alteraciones. Grandes vasos mediastínicos de trayecto y calibre conservados. No se observan adenopatías mediastínicas. Esqueleto torácico sin lesiones óseas destructivas. Nódulo mamario sólido de contorno lobulado en cuadrante inferointerno derecho de 22 x 13 mm, con áreas hipodensas, concordante con el antecedente.

Impresión diagnóstica:
Examen sin evidencia de diseminación torácica.